TOMOGRAFÍA COMPUTADA DE TÓRAX

DESCRIPCIÓN DE HALLAZGOS:
Árbol tráqueo-bronquial principal permeable. Pulmones adecuadamente insuflados. En el presente control se evidencia una clara disminución de las opacidades parcheadas en vidrio esmerilado bilaterales persistiendo el infiltrado reticular intralobulillar y las bronquiolectasias por tracción. No se observa panalización ni patrón de distribución particular, solo discreto predominio hacia la periferia pulmonar. Algunos pequeños quistes pulmonares sin variaciones. No se observa derrame pleural. No se observa linfonodos mediastínicos aumentados de tamaño. Cámaras cardiacas de tamaño normal, sin derrame pericárdico. La aorta ascendente mide 40 mm y la descendente 25 mm. La arteria pulmonar principal mide 31 mm. Calcificaciones parietales aórticas. Llama la atención el aumento de densidad difuso del parénquima hepático.

IMPRESIÓN:
Enfermedad pulmonar intersticial difusa con disminución del compromiso al comparar con estudio anterior. Aumento de calibre de la arteria pulmonar. Aterosclerosis aórtica.